Tomografía computada de tórax
Descripción de hallazgos: Árbol traqueo-bronquial principal permeable. Atelectasia subsegmentaria lingular inferior. No se observa imágenes de condensación. Nódulo sólido de 5 mm que ha aumentado de tamaño (medía 4 mm) en el segmento ápico-posterior del lóbulo superior izquierdo (imagen 60). Nódulo sólido de 3 mm en el segmento posterior del lóbulo superior derecho (imagen 108), previamente medía 2 mm. No se observa derrame pleural ni neumotórax. Corazón de tamaño normal. No se observa derrame pericárdico. Grandes vasos mediastínicos de calibre normales. Hipoplasia de arteria vertebral derecha. Adenopatías subcarinales de hasta 17 mm en su eje menor, sin cambios. Los restantes linfonodos mediastínicos no superan los 10 mm y no presentan variaciones significativas. Persiste engrosamiento parietal neoplásico del esófago distal, que se extiende a través de la curvatura menor gástrica. Esqueleto torácico sin lesiones traumáticas ni infiltrativas evidentes.
Impresión: Aumento de tamaño de los nódulos pulmonares de los lóbulos superiores. Resto del estudio sin cambios significativos.